TC de tórax

Hallazgos:
Árbol tráqueo-bronquial principal permeable. Grandes vasos mediastínicos de trayecto y calibre normal. Pulmones bien insuflados, sin sombras de condensación ni nódulos. No se observa derrame pleural. No se observa linfonodos mediastínicos aumentados de tamaño, alguno de ellos calcificados. Corazón de tamaño normal. Calcificaciones en zona de proyeccion del velo anterior de la válvula mitral. Alambres de cerclaje en esternón Ausencia de vesícula biliar, con clip quirúrgicos en relación al lecho vesicular.´